INFORME DE TC DE TÓRAX
HALLAZGOS: Examen limitado por artefacto de movimiento. Cateter venoso central yugular interno derecho con extremo distal en vena cava superior. Marcapasos unicameral, con cable indemne ingresando por vena subclavia izquierda, con electrodo con mecanismo de fijación pasiva en ventrículo derecho. Sonda enteral avanzada hacia el abdomen. Árbol tráqueo-bronquial principal permeable. La aorta ascendente mide 31 mm y la descendente 23 mm Calcificación parietal de aorta ascendente, arco aórtico, aorta descendente y arterias coronarias. Calcificación del anillo valvular mitral. Corazón de tamaño normal. Pulmones moderadamente insuflados, con tenues opacidades en banda, mayores en las bases, compatibles con atelectasias subsegmentarias. Derrame pleural bilateral moderado. No se observa linfonodos mediastínicos aumentados de tamaño. No se observan lesiones del esqueleto torácico. Bocio intratorácico a expensas del lóbulo derecho.
IMPRESIÓN: Marcapasos unicameral, ingresando por vena subclavia izquierda, con electrodo en ventrículo derecho. Extensa ateromatosis cálcica de aorta torácica, arterias coronarias. Derrame pleural bilateral. Pequeñas atelectasias pulmonares subsegmentarias bilaterales. Bocio.